Tomografía computada de tórax

Hallazgos:
Árbol traqueo-bronquial principal permeable. Secreciones traqueales. Pulmones sin focos de condensación. Pequeño nódulo 3 mm en el lóbulo superior izquierdo sin variaciones significativas de tamaño desde 2018 (Imagen 144). Trazas de enfisema pulmonar centrolobulillar y leve enfisema paraseptal. No se observa derrame pleural. Bandas atelectásicas subsegmentarias en lóbulo medio, língula y segmento basal posterior del lóbulo inferior derecho. Corazón de tamaño normal. No se observa derrame pericárdico. Grandes vasos mediastínicos de trayecto y calibre normales. No se observa linfonodos mediastínicos aumentados de tamaño. Esqueleto torácico sin lesiones. Reservorio de quimioterapia subcutáneo pectoral derecho, con extremo de catéter en vena cava superior.

Impresión:
Enfisema pulmonar. Sin evidencia de diseminación secundaria.